HALLAZGOS: Árbol tráqueo-bronquial principal permeable. No se observa focos de condensación. Persiste extenso enfisema y elementos de fibrosis pulmonar bilateral, que no ha variado significativamente respecto a estudio previo. Nódulo sólido lingular inferior de 12 mm, estable en tamaño, con aparición de pequeñas imágenes aéreas en su espesor. No se observa derrame pleural. Tronco de la arteria pulmonar mide 30 mm. Aorta permeable, aumentada de calibre, en su porción ascendente mide 40 mm, con placas de ateroma calcificadas parietales aórticas y en troncos supraaórticos. Linfonodos mediastínicos aumentados de tamaño hasta 12 mm. . Corazón aumentado de tamaño, con crecimiento biauricular. Calcificaciones en arterias coronarias. Hernia hiatal por deslizamiento.
IMPRESIÓN DIAGNÓSTICA: Enfisema asociado a fibrosis pulmonar. Nódulo sólido lingular estable en tamaño. Dilatación del tronco de la arteria pulmonar y de aorta ascendente. Adenopatías mediastínicas. Ateromatosis cálcica aórtica, de troncos supraaórticos y arterias coronarias.